Tomografía computada de tórax

Hallazgos:
AORTA TORACICA Grado de calcificación Válvula aortica: Calcificación severa (grado 4). Aorta ascendente: Calcificación leve, con algunas placas calcificadas. Irregularidad parietal con placas no calcificadas, polipoideas de aspecto vulnerable en la aorta descendente. Mediciones de raíz aortica Anillo valvular aórtico Diámetro máx. de anillo 25.7 mm Diámetro min. de anillo 19.2 mm Área de anillo 3.75 cm 2 Perímetro: 7.12 cm Raíz aortica y aorta ascendente Senos de Valsalva 29 mm Diámetro min unión sino-tubular 25 mm Diámetro máximo aorta ascendente mm Tronco coronario izq-anillo: 13.8mm Coronaria derecha -anillo 11.5 ANGULO MEJOR PROYECCION DE TRABAJO Oblicua anterior derecha: 1 ° ; craneal: 13 ° ILIACAS DERECHO IZQUIERDO Diam min Calcio Tortuosidad Diam min Calcio Tortuosidad Ostium iliaca común 9,5 mm Si No 10 Si No Iliaca común 11,3 Si No 12,5 No No Iliaca externa 7,9 No No 7,3 No No Femoral común 7,7 No No 7,5 No No Placa parcialmente calcificada de superficie irregular en el segmento ilíaco común derecho. AORTA ABDOMINAL: Diam max 22 mm Diam min 15,3 mm AAA: no Grado de calcio: Leve. Placas no calcificadas polipoideas irregulares, que no genera estenosis significativa. Estenosis arterias renales: no Otros hallazgos: Leve calcificación de arterias coronarias. Engrosamiento de las paredes bronquiales con algunas áreas de impactación mucosa. Bronquiectasias cilíndricas bilaterales. Opacidades en vidrio esmerilado bilaterales, de distribución peribronquial. Patrón de atenuación en mosaico bilateral. Tronco de la arteria pulmonar mide 29 mm. Aurícula izquierda de tamaño aumentado, tiene un área aproximada de 28 cm². Calcificación severa, transmural, del anillo valvular mitral, y de la fibrosa mitroaórtica.

Impresión:
Accesos vasculares iliofemorales de amplitud suficiente. Ateromatosis cálcica aortocoronaria. Placas polipoideas no calcificadas en aorta descendente toracica Opacidades en vidrio esmerilado posiblemente inflamatorias y patrón de atenuación en mosaico bilateral, sugerente de bronquiolitis. Calcificación severa del anillo valvular mitral.